HALLAZGOS: Vía aérea principal permeable. No se observa imágenes de condensación. No han aparecido nódulos sospechosos. Persisten las pequeñas opacidades nodulares basales izquierdas, sin cambios.. Pericardio sin alteraciones. No se observa derrame pleural. Corazón de tamaño normal. Grandes vasos mediastínicos de calibre y trayecto normales. Escasas placas calcicas en aorta. No se observan adenopatías mediastínicas. Linfonodos retrocrurales y cervicales inferiores sin cambios significativos. Esqueleto torácico sin lesiones infiltrativas evidentes. Nódulos tiroideos hipodensos bilaterales. Reservorio de quimioterapia en región pectoral izquierda con catéter con extremo distal en vena cava superior.
IMPRESIÓN: Examen sin hallazgos sugerentes de diseminación torácica. Opacidades nodulares sin cambios respecto al estudio previo. Leve ateromatosis aórtica.